Informe de TC de tórax
Hallazgos: Árbol tráqueo-bronquial principal permeable. Se observan algunas secreciones intraluminales para el bronquio de la língula. Atelectasia cicatricial parcial de la língula. Se observa un nódulo de 7 mm, en el lóbulo inferior derecho (163), con calcificaciones en su interior, asociado a una banda parenquimatosa de aspecto cicatricial. No se observan focos de condensación. No se observa derrame pleural. Grandes vasos mediastínicos de trayecto y calibre conservado. Placas de ateroma, en aorta torácica, vasos supraaórticos y arterias coronarias. Corazón de tamaño normal. Linfonodo hiliar derecho prominente. No se observan lesiones óseas traumáticas ni destructivas del esqueleto óseo torácico.
Impresión diagnóstica: Nódulo pulmonar derecho, inespecífico, con mayor probabilidad un hallazgo benigno. Atelectasia cicatricial de la língula.